Tomografía computada de tórax

Hallazgos:
Examen técnicamente adecuado, con buena opacificación de la arteria pulmonar y sus ramas, con artefacto de movimiento hacia las bases pulmonares. No se observan defectos de llene en el árbol arterial pulmonar que sugieran trombos. Tronco de la arteria pulmonar de 25 mm de diámetro. Brazo levemente aumentado de tamaño a expensas de la aurícula derecha, con relación VD/VI < 1. Grandes vasos mediastínicos sin alteraciones. No se observa linfonodos mediastínicos aumentados de tamaño. Superficies pleurales y pericardio sin alteraciones. Árbol traqueo-bronquial principal permeable. Pulmones sin imágenes de condensación ni nódulos mayores de 5 mm. Atelectasias subsegmentarias basales posteriores bilaterales, en el lóbulo medio y língula. Esqueleto torácico sin lesiones infiltrativas evidentes. Pequeña imagen sugerente de hemangioma del cuerpo vertebral D12 de aproximadamente 20 mm.

Impresión diagnóstica:
Examen sin evidencias de tromboembolismo pulmonar. Atelectasias subsegmentarias basales posteriores bilaterales, lóbulo medio y língula.